Hallazgos: Adquisición en espiración, lo que degrada la calidad de imagen. Vía aérea principal permeable, con secreciones en el lumen de la tráquea, bronquios fuentes y vía aérea periférica. Engrosamiento de las paredes bronquiales. Extenso enfisema centrolobulillar y panacinar de predominio en el lóbulo inferior izquierdo. Opacidad nodular de márgenes irregulares en el segmento apical del lobulo superior derecho, que que contacta la pared posterolateral derecha de la tráquea, mide aproximadamente 32 x 27 mm en el plano axial. Pequeños focos de condensación nodulares periféricos en el lóbulo superior izquierdo, segmento posterior del lóbulo superior derecho, lóbulo inferior derecho y segmento basal lateral del lóbulo inferior izquierdo, no presentes en examen previo. No se observa derrame pleural o pericardico. Corazón de tamaño normal. Ateromatosis coronaria. Grandes vasos mediastinicos de trayecto y calibre conservado. Ateromatosis aortica y de vasos supraaorticos. No se observa adenopatías mediastínicas. Esqueleto toracico sin lesiones traumaticas ni infiltrativas evdentes.
Impresión: Opacidad nodular del lobulo superior derecho, que puede ser de origen inflamatorio o neoplásico. Pequeños focos de condensación bilaterales. Extenso enfisema pulmonar. Ateromatosis aortocoronaria y de vasos supraaorticos.